Informe de TC de tórax

Hallazgos:
Vía aérea principal permeable. No se observan focos de condensación ni nódulos pulmonares sospechosos. No se observa derrame pleural. Grandes vasos mediastínicos de trayecto y calibre conservados. En particular, la aorta torácica no presenta placas de ateroma significativas. Corazón aumentado de tamaño, con marcado crecimiento de la aurícula izquierda. Gruesas calcificaciones en plano valvular mitral. Linfonodos mediastínicos de hasta 10 mm. Pequeña hernia hiatal por deslizamiento y pequeñas hernias diafragmáticas posteriores con contenido adiposo.

Impresión diagnóstica:
Signos de valvulopatía mitral. Cardiomegalia, con dilatación severa de la aurícula izquierda.